Tomografía computada de tórax
Descripción de hallazgos: Vía aérea principal permeable. Escasas secreciones en ambos bronquios fuentes. Discreto engrosamiento bronquial central. No se observan focos de condensación. Dos nódulos sólidos en el segmento anterior del lóbulo superior derecho, el mayor de ellos mide 5 mm. Moderado a severo derrame pleural izquierdo asociado a atelectasia pasiva del lóbulo inferior izquierdo y língula. La superficie pleural no muestra engrosamientos nodulares ni realce patológico. Corazón de tamaño normal. Discreta cantidad de líquido pericárdico anterior. Grandes vasos mediastínicos de calibre y trayecto normales. Discretas placas de ateroma calcificados en el arco aórtico. No se observan adenopatías mediastínicas ni hiliares. Esqueleto óseo sin lesiones destructivas. Discretos cambios degenerativos de la columna dorsal. Fractura costal derecha en la octava.
Impresión: Moderado a severo derrame pleural izquierdo, asociado a atelectasia pasiva adyacente. Pequeños nódulos sólidos pulmonares derechos de aspecto indeterminado. Discreta ateromatosis aórtica.